Hallazgos:
El corazón impresiona aumentado de tamaño. En el parénquima pulmonar se aprecia engrosamiento difuso de paredes bronquiales y septos engrosados en las regiones inferiores. Derrame pleural bilateral y condensación atelectásica bibasal. Tráquea y bronquios principales permeables. No se observan linfonodos mediastínicos aumentados de tamaño. Linfonodos axilares aumentados de tamaño con un diámetro de hasta 1.9 cm.

Impresión diagnóstica:
Corazón aumentado de tamaño. Las alteraciones visibles en el parénquima pulmonar son compatibles con insuficiencia cardíaca.